TC de tórax

Hallazgos:
Examen limitado por artefacto de movimiento y espiración. Tráquea permeable. El bronquio fuente izquierdo presenta secreciones en su interior Extenso derrame pleural bilateral de predominio izquierdo, que condiciona atelectasias pasivas de casi la totalidad del pulmón izquierdo, del lóbulo inferior derecho y subsegmentaria del lóbulo medio. La densidad del parénquima atelectásico y condensado es heterogénea con áreas de menor densidad. Se observa imagen de relleno alveolar y vidrio esmerilado del área de parénquima parcialmente aireado del lóbulo superior izquierdo. Placas pleurales calcificadas Grandes vasos mediastínicos de trayecto y calibre normal. La aorta ascendente mide 33 mm y el tronco de la arteria pulmonar mide 29 mm. Ateromatosis cálcica de arco aórtico, aorta descendente y arterias coronarias. Cardiomegalia. Pericardio fino. No se observa linfonodos mediastínicos aumentados de tamaño. Catéter venoso yugular derecho con extremo en vena cava superior Sonda enteral con extremo en cuerpo gástrico. Fractura por aplastamiento con acuñamiento de la plataforma vertebral de L1. Imagen hipodensa de13 UH de atenuación en este estudio sin contraste, que mide 93 x 74 mm, desplazando el riñón derecho, que pudiera corresponder a un quiste renal o hepático.

Impresión diagnóstica:
Severo derrame pleural bilateral de predominio izquierdo, Atelectasia y condensación pulmonar bilateral según lo descrito. Placas pleurales calcificadas, que puede estar en contexto de enfermedad pleural por asbesto. Cardiomegalia. Ateromatosis cálcica aórtica y de arterias coronarias. Fractura por aplastamiento del cuerpo vetebral de L1.